TC de tórax

Hallazgos:
Se logra adecuado contraste a nivel de arteria pulmonar y ramas segmentarias. En la rama para segmentos basal posterior del LID y rama subsegmentaria basal izquierda se observan defectos de llene compatible con trombos Arteria pulmonar a nivel de la bifurcación de calibre normal, mide 28 mm. Leve cardiomegalia a expensas de ambas aurículas. Relación VD/VI menor a 1. Aorta de calibre normal, con placas ateromatosas calcificadas marginales. Árbol tráqueo-bronquial principal permeable. No se observan imágenes de condensación. Enfisema centrolobulillar y paraseptal de predominio en lóbulos superiores, con algunas bulas de hasta 39 mm. No se observa derrame pleural. Linfonodos medistínicos aumentados de tamaño hasta 14 mm en ubicación paratraqueal inferior derecha. Algunos linfonodos calcificados. Fractura por aplastamiento, con acuñamiento anterior de cuerpo vertebral T11. Aumento de la cifosis dorsal Incidentalmente se observa colelitiasis.

Impresión diagnóstica:
Tromboembolismo pulmonar segmentario a derecha y subsegmentario a izquierda, sin signos de sobrecarga de cavidades derechas. Leve cardiomegalia Ateromatosis aórtica. Enfisema centrolobulillar y paraseptal Linfonodos mediastínicos aumentados de tamaño Fractura por aplastamiento con acuñamiento anterior de cuerpo vertebral T11 Colelitiasis